Tomografía computada de tórax

Hallazgos:
Vía aérea traqueo bronquial permeable. Nódulo pulmonar en LSI de 10 mm con componente sólido de 5 mm y márgenes en vidrio esmerilado que persiste de similar tamaño respecto a examen anterior. Otros nódulos y opacidades nodulares pulmonares sólidas también sin variaciones. Superficies pleurales y pericárdicas sin alteraciones. Grandes vasos de calibre y trayectos normales. El tronco de la arteria pulmonar mide 15 mm y la aorta ascendente mide 31 mm. No se observan adenopatías mediastínicas mayores a 10 mm. Esqueleto óseo sin lesiones destructivas. Cambios post cirugia de revascularización miocárdica.

Impresión:
Nódulo subsólido pulmonar izquierdo persistente, sospechoso de una lesión neoplásica. Resto de los nódulos sin cambios.